Informe de TC de tórax

Descripción de hallazgos:
Tráquea y bronquios principales de calibre normal, permeables. Leve engrosamiento de las paredes bronquiales. Pulmones sin focos de condensación. Escaso enfisema paraseptal en el ápice del lóbulo superior derecho. Nódulos sólidos de disposición aleatoria, subpleural en el segmento lingular de 6 mm (imagen 168), yuxtacisural en el segmento lateral del lóbulo medio de 3 mm, en el segmento medial del lóbulo medio de 4 mm (imagen 190), en el segmento anterior del lóbulo inferior derecho de 10 mm (imagen 192) y otro de 2 mm (imagen 197), subpleural segmento lateral del lóbulo inferior izquierdo de 2 mm, en el segmento posterior del lóbulo inferior derecho de 7 mm (imagen 268), todos los cuales no estaban presentes en estudio previo. No se observa derrame pleural. Superficie pleural lisa. Linfoadenopatía prevertebral derecha de 13 mm, que no estaba presente en examen previo. Resto de linfonodos mediastínicos menores de 10 mm. Grandes vasos mediastínicos de calibre y trayecto normal. Corazón de tamaño normal, sin derrame pericárdico. Hernia hiatal por deslizamiento.

Impresión:
Múltiples nódulos pulmonares bilaterales de aparición reciente, que sugieren enfermedad metastásica intratorácica. Linfoadenopatía prevertebral derecha.